Tomografía computada de tórax

Hallazgos:
Aorta de calibre y trayecto normal. No se observan imágenes de disección, hematoma intramural, ni ulcera penetrante. Se logra adecuado contraste a nivel de la arteria pulmonar, de calibre normal (25 mm de diámetro). No se observan defectos de llene sugerentes de trombos. Relación ventrículo derecho / ventrículo izquierdo menor a 1. No se observan linfonodos mediastínicos aumentados de tamaño. No se observa derrame pleural. Corazón de tamaño normal. No presenta derrame pericárdico. No se observan fracturas a nivel óseo. En cortes abdominales se visualiza dos lesiones en el riñón izquierdo, compatibles con quistes simples. Arbol traqueo bronquial principal permeable.

Impresión:
Examen negativo para tromboembolismo pulmonar. No se observan imágenes sugerentes de disección, hematoma intramural, ni úlcera penetrante de la aorta. Quistes simples renales izquierdos.